Hallazgos: Vía aérea principal permeable. Engrosamiento pleuroparenquimatoso apical izquierdo con calcificaciones en su espesor, sin cambios. Nódulos sólidos, el mayor de hasta 7 mm en la língula (imagen 208), sin cambios respecto a estudio previo. Múltiples nódulos pulmonares sólidos en lóbulo inferior izquierdo menores a 5mm (imágenes 232, 242, 243, 255), sin cambios. Compara con estudio previo no observo opacidades pulmonares nuevas. No se observa derrame pleural. Corazón de tamaño normal. Pericardio sin alteraciones. Grandes vasos mediastínicos de trayecto y calibre normales. Linfonodos calcificado paratraqueal inferior derecho y paraaórtico. Adenopatía de 10 mm en hilio pulmonar derecho, que ya estaba presente en estudio previo. Pequeño quiste coloideo tiroideo derecho de 5 mm, sin cambios. Esqueleto torácico sin lesiones infiltrativas.
Impresión: Lesión pleuroparenquimatosa apical izquierda retráctil, múltiples nódulos pulmonares, que permanecen estables, no se demostró opacidades pulmonares nuevas.